TC de tórax

Descripción de hallazgos:
Árbol tráqueo-bronquial principal permeable. Grandes vasos mediastínicos de trayecto y calibre normal. Arteria pulmonar y ramas principales permeables. Pulmones hipoinsuflados, condensaciones atectasicas bibasales. Tubulizacion y ascenso del estomago hacia mediastino posterior, con prolapso focal de éste hacia la cavidad pleural derecha, formándose un reservorio. Hidroneumotorax a derecha, con tubo de drenaje cuyo extremo distal se ubica en segmento superior del LID. Moderado derrame pleural a izquierda. En las adquisiciones tempranas se observa derrame pleural acumulado en el receso preaortico, simulando una colección mediastínica. No se observa linfonodos mediastínicos aumentados de tamaño. Corazón de tamaño normal. Enfisema de pared torácica izquierda.

Impresión:
Ascenso gástrico con prolapso hacia cavidad pleural. Hidroneumotórax derecho. Moderado derrame pleural a izquierda Condensaciones atelectasicas bibasales.